Informe de TC de tórax
Hallazgos: Traquea y bronquios permeables y de calibre normal. Bronquios de grosor conservado. En ambos pulmones se observan opacidades nodulares en vidrio esmerilado de distribución centro lobulillar, más numerosos en el pulmón izquierdo. No se observan focos de consolidación pulmonar. Superficies pleurales normales. Grandes vasos de configuración normal. Las medidas de la aorta son las siguientes: - Anillo valvular: 20 mm - Porción sinusal: 33 mm. - Unión sinotubular: 23 mm. - Aorta ascendente: 27 mm. - Arco transverso: 20 mm. - Istmo aórtico: 19 mm. - Aorta descendente 23 mm. - Aorta abdominal: 21 mm. El tronco de la arteria pulmonar principal mide 29 mm. Corazón aumentado de tamaño. Pericardio normal. Numerosos linfonodos mediastínicos de tamaño límite normal superior. Quistes hepáticos. Lesión focal hepática en el lóbulo derecho de 4 cm, con llene periférico nodular. Quistes renales izquierdos.
Impresión: - Las alteraciones visibles del parénquima pulmonar pueden corresponder a un cuadro infeccioso. La posibilidad de un edema pulmonar parece menos probable, dado que no se observa engrosamiento bronquial ni de septos inter lobulillares. - Adenopatías mediastínicas. - Cardiomegalia. - Sin evidencias de coartación aórtica actual. - Quiste hepáticos. - Hemangioma hepático.